Descripción de hallazgos:
Tráquea y bronquios principales permeables. Engrosamiento bronquial difuso bilateral. Atelectasias subsegmentarias en ambas bases pulmonares y en língula. En el parénquima pulmonar se identifica opacidades centrolobulillares en árbol en brote en língula y lóbulo inferior izquierdo. No se observa panalización ni signos de fibrosis. Pleura y pericardio sin alteraciones. Corazón de tamaño normal. Grandes vasos mediastínicos de calibre normal. Linfonodos mediastínicos e hiliares de tamaño normal. No se observan lesiones óseas traumáticas ni destructivas. Pequeña lesión hipodensa de 7 mm en el bazo.

Impresión:
Hallazgos compatibles con bronquiolitis del lóbulo inferior izquierdo y língula, posiblemente de etiología inflamatoria-infecciosa. Examen sin signos sugerentes de fibrosis pulmonar.